Hallazgos: Se obtuvo adecuada representación del tronco y ramas de la arteria pulmonar, se observan permeables sin evidencia de tromboembolismo. Aorta torácica de calibre normal con ateroma leve parietal no complicado. Corazón de tamaño conservado, sin dilatación de VD. Tráquea y grandes bronquios permeables. Extensos focos de consolidación con broncograma aéreo de los segmentos basales de ambos lóbulos inferiores, y focos parcheados en ambos lóbulos superiores. No observo derrame pleural. Adenopatías mediastínicas en compartimento paratraqueal y subcarinal no confluentes de aspecto reactivas.
Impresión: Examen negativo para tromboembolismo pulmonar. Extensa neumonía multifocal de predominio en lóbulos inferiores.